Tomografía computada de tórax

Descripción de hallazgos:
Examen técnicamente adecuado, con buena opacificación de la arteria pulmonar y sus ramas. No se observan defectos de llene en el árbol arterial pulmonar compatibles con trombos. Tronco de la arteria pulmonar de 29 mm de diámetro. Cámaras cardiacas de tamaño conservado, con relación VD/VI < 1. Calcificaciones pericárdicas. Aorta de trayecto y calibre en normal. Ateromatosis aórtica. Estenosis crítica en el segmento distal de vena cava superior. Múltiples pequeñas colaterales mediastínicas, aparentemente venosas. También se identifican colaterales venosas en la pared torácica anterior y lumbares posteriores. Dilatación de la vena ácigos y hemiácigos. No se observan linfonodos mediastínicos aumentados de tamaño. Superficies pleurales sin alteraciones. Árbol traqueo-bronquial principal permeable. No se observan imágenes de condensación. Ocupación nodular con halo en vidrio esmerilado en segmento apical del lóbulo superior derecho, que mide 4 mm. Atelectasias subsegmentarias en lóbulo inferior izquierdo. Esqueleto torácico sin lesiones traumáticas ni infiltrativas evidentes. Lesión hipodensa de densidad quística en la cola del páncreas que mide 12 mm.

Impresión diagnóstica:
Examen sin evidencias de tromboembolismo pulmonar. Opacidad nodular con halo en vidrio esmerilado que puede estar en contexto inflamatorio - Infeccioso. Se sugiere controlar. Calcificaciones pericárdicas. Estenosis crítica en segmento distal de vena cava superior. Ateromatosis aortica. Lesión de densidad quística en la cola del páncreas.